TOMOGRAFÍA COMPUTADA DE TÓRAX
HALLAZGOS: Árbol tráqueo-bronquial principal permeable. Un nódulo pulmonar en el segmento anterior del lóbulo superior derecho mide 2 mm, versus 3 mm en estudio previo (Imagen 82). Nódulos calcificados menores de 3 mm bilaterales. No se observan imágenes de condensación. No se observa derrame pleural. Grandes vasos mediastínicos de trayecto y calibre normal. No se observa linfonodos mediastínicos aumentados de tamaño. Corazón de tamaño normal. No se observan lesiones óseas destructivas o infiltrativas.
IMPRESIÓN: Pequeño nódulo pulmonar de naturaleza indeterminada, de menor tamaño que en estudio previo.